HALLAZGOS:
Árbol tráqueo-bronquial principal permeable. Ha aparecido un nódulo parcialmente sólido de 5 mm en el segmento apicoposterior del LSI. Persisten múltiples opacidades nodulares en vidrio esmerilado mal definidas, bilaterales, la mayor de 11 mm en el LID (IM 77). Persisten tenues áreas focales de vidrio esmerilado periférico en el LID, de leve mayor tamaño. Atelectasias subsegmentarias en LSD y LID de aspecto residual. Previamente la lesión del LSD era una condensación periférica mejor definida. Incipiente fibrosis periostifitaria. Superficie pleural y pericardio sin alteraciones. Silueta cardiaca aumentada de tamaño. Grandes vasos mediastínicos de trayecto conservado. Aumento de calibre del tronco de la arteria pulmonar, mide 32 mm. No se observan linfonodos mediastínicos aumentados de tamaño ni derrame pleural. Esqueleto óseo sin lesiones destructivas. Pectus excavatum. Hernia hiatal por deslizamiento.

IMPRESIÓN:
Opacidades en vidrio esmerilado mal definidas de mayor número y tamaño que en examen previo, de probable etiología inflamatoria. La presencia de opacidades migratorias plantea el diagnóstico diferencial con neumonia organizada. Atelectasias derechas, de aspecto residual-cicatricial. Dilatación del tronco de la arteria pulmonar. Silueta cardíaca de tamaño aumentado.